Tomografía computada de tórax

Hallazgos:
Examen con insuficiente inspiración. Logra buena opacificación de la arteria pulmonar y sus ramas. No se observan defectos de llene en el árbol arterial pulmonar compatibles con trombos. Tronco de la arteria pulmonar de calibre normal, mide 27 mm de diámetro. Cámaras cardiacas de tamaño conservado, con relación VD/VI < 1. Grandes vasos mediastínicos de trayecto y calibre normales, con ateromatosis parcialmente calcificada aórtica, de vasos supraaorticos y de arterias coronarias. Se observan adenopatias mediastínicos paratraqueales y subcarinales de hasta 16 mm. Superficies pleurales sin alteraciones. Leve derrame pericárdico. Vía aérea principal permeable, con leve engrosamiento peribroncovascular de predominio en lóbulos inferiores. Opacidad apical derecha con retracción pleural y elevación de las estructuras hiliares de aspecto cicatricial. Extenso enfisema panacinar. No se observan imágenes de condensación. Nódulo solido de 10 mm en segmento lateral del lóbulo medio, con hipodensidad central que pudiera corresponder a tejido adiposo (imagen 96) Múltiples lesiones focales hepaticas de aspecto quísticas. Dilatación de la via biliar intra y extrahepática sin identificar un factor obstructivo evidente. Nódulo suprarrenal izquierdo de 15 mm. Lesiones hipodensas renales izquierdas, indetermionada.

Impresión:
Examen sin evidencias de tromboembolismo pulmonar. Extenso enfisema panacinar. Nódulo pulmonar en lóbulo medio que se sugiere comparar con estudios previos. Ateromatosis aortocoronaria y de vasos supraaorticos. Leve derrame pericardico. Adenopatias mediastínicas. En cortes abdominales se observan lesiones focales hepaticas, renales izquierdas, nódulo suprarrenal izquierdo y dilatación de la via biliar, hallazgos que se sugieren caracterizar con tomografía computada de abdomen y pelvis con contraste.